TC de tórax

Hallazgos:
Árbol traqueobronquial principal permeable. Pulmones sin imágenes de condensación ni nódulos sospechosos. Leve enfisema pulmonar paraseptal y trazas de enfisema centrolobulillar. Superficies pleurales y pericardio sin alteraciones. Corazón de tamaño normal. Grandes vasos mediastínicos de calibre y trayecto normal. Linfonodos mediastínicos y axilares de tamaño normal. Esqueleto torácico sin lesiones traumáticas ni destructivas. Leves cambios degenerativos en columna dorsal. Aumento difuso de tamaño de la glándula tiroides.

Impresión:
Estudio sin evidencia de diseminación torácica de primario conocido. Enfisema pulmonar leve. Bocio difuso.